TC de tórax

Hallazgos:
Se logra adecuado contraste a nivel de arteria pulmonar y ramas segmentarias. No se observan defectos de llene sugerentes de trombos. Arteria pulmonar a nivel de la bifurcación de calibre normal. Presenta un diámetro de 22 mm. Cámaras cardiacas de tamaño normal, sin desviación de septo y con relación VD/VI menor a 1. Calcificaciones en el plano valvular aórtico. Árbol tráqueo-bronquial principal permeable. Grandes vasos mediastínicos de trayecto y calibre normal. Placas de ateroma, algunas con calcificaciones, en la aorta y vasos arteriales supraaórticos. Pulmones bien insuflados, sin imágenes de condensación ni nódulos mayores de 4 mm. Nódulo calcificado del segmento superior del lóbulo inferior derecho de 3 mm. No se observa derrame pleural. No se observa linfonodos mediastínicos aumentados de tamaño. En los cuerpos vertebrales de T1, T4 a T12, en algunos elementos vertebrales posteriores, en ambas escápulas, en los arcos costales 2 a 8 y 10 a derecha, y en los arcos costales 1 a 8 a izquierda se observa múltiples imágenes focales escleróticas.

Impresión diagnóstica:
Examen negativo para tromboembolismo pulmonar. Lesiones focales escleróticas múltiples del esqueleto axial, que podrían corresponder a implantes secundarios. Calcificación del plano valvular aórtico. Ateromatosis aórtica y de los troncos arteriales supraaórticos.